Informe de TC de tórax
Descripción de hallazgos: Árbol tráqueo bronquial principal permeable. Persiste leve enfisema paraseptal. Pulmones adecuadamente insuflados sin imágenes de condensación. Han aparecido pequeños nódulos pulmonares bilaterales, de hasta 3 mm, p.ej. Dos de ellos en el lóbulo inferior izquierdo (imagen 107 y 119). Opacidad nodular de 5 mm en el lóbulo inferior derecho (imagen 109). Imágenes de reticulado en ambos lóbulos inferiores con bronquiolectasias aisladas, sin cambios. Superficies pleurales y pericardio sin alteraciones. Corazón de tamaño normal. Ateromatosis de las arterias coronarias. Grandes vasos mediastínicos de trayecto y calibre normales. Linfonodos paracardíaco de hasta 7 mm. Ganglios de la cadena mamaria derecha levemente aumentados de tamaño. Adyacente a la vena pulmonar inferior se observa un nódulo de 2,2 cm que no estaba presente en estudio previo y que envuelven la pequeña vena del lóbulo inferior derecho. Esqueleto torácico sin lesiones traumáticas ni infiltrativas evidentes. Espondilosis dorsal Nódulo tiroideo izquierdo descrito en examen previo sin cambios significativos
Impresión diagnóstica: Nódulo adyacente a la vena pulmonar inferior derecha que no estaba presente previamente, compatible con metástasis. Aparición de nódulos pulmonares pequeños que deben corresponder también a implantes secundarios. Adenopatías paracardíacas.